Antecedentes: Neumonía.
Descripción de hallazgos: Tráquea y bronquios permeables, de calibre normal. Persiste las opacidades reticulares bilaterales descritas previamente, sin cambios significativos. En la base hemitórax izquierdo persisten también los focos de relleno alveolar de distribución peribronquial, de leve mayor extensión que en el estudio previo. También se observa un foco de condensación la región posterior del lóbulo inferior derecho, adyacente a la cisura, que no era evidente en el estudio anterior. En el resto del parénquima pulmonar no se observan cambios. Superficies pleurales normales, sin derrame. Corazón y grandes vasos sin variaciones. No se observan adenopatías mediastínicas o hiliares. Tiroides estructura heterogénea. No se observan lesiones óseas.
Impresión: Pequeño focos de relleno alveolar basal izquierdo de leve mayor extensión que en el estudio anterior. Foco de condensación posterior en el hemitórax derecho. Resto el estudio sin variaciones.